Informe de TC de tórax

Hallazgos:
Árbol traqueo-bronquial principal permeable. Pulmones adecuadamente insuflados, sin imágenes de condensación. Zona de engrosamiento pleural nodular de 6 mm de espesor en el aspecto posterior del segmento ápico-posterior del LSI. Nódulo de 4 mm en el segmento basal anterior del LII. No se observa derrame pleural. Corazón de tamaño normal. No se observa derrame pericárdico. Grandes vasos mediastínicos de trayecto y calibre normales. No se observan linfonodos mediastínicos aumentados de tamaño. Esqueleto torácico sin lesiones.

Impresión:
Pequeño nódulo pulmonar de naturaleza indeterminada. Zona de engrosamiento pleural nodular izquierdo, inespecífico.